TC de tórax

Descripción de hallazgos:
Árbol traqueo-bronquial principal permeable, con pequeño traqueocele derecho de 11mm. Pulmones moderadamente insuflados, sin imágenes de condensación ni nódulos sospechos. Pequeñas áreas de enfisema centrolobulillar bilateral. Bandas atelectásicas subsegmentarias bibasales. No se observa neumotórax. Escasa cantidad de derrame pleural izquierdo, laminar. Corazón de tamaño normal.No hay derrame pericárdico. Grandes vasos mediastínicos de trayecto y calibre normales. No se observan linfonodos mediastínicos aumentados de tamaño. Fracturas costales izquierdas sin desplazamiento significativo, con compromiso del aspecto posterior del primer arco, segmento anterolateral del segundo, tercero y cuarto. Fractura del aspecto lateral de la clavícula izquierda, sin desplazamiento significativo, no se evidencia compromiso articular.

Impresión:
Discreto enfisema pulmonar. Pequeño traqueocele derecho. Fracturas costales izquierdas.Atelectasias bibasales.Escasa cantidad de derrame pleural izquierdo.